INFORME DE TC DE TÓRAX

DESCRIPCIÓN DE HALLAZGOS:
Vía aérea central principal permeable. Los pequeños focos de condensación periféricos en el segmento apical del lóbulo superior derecho, muestran menor densidad y tamaño. No se han agregado nuevos focos en otros segmentos pulmonares. Disminución significativa del derrame pleural derecho, actualmente leve. Pigtail de drenaje en el aspecto lateral de la cavidad pleural. Leve aumento del derrame pleural izquierdo, siendo también leve. Atelectásicas bilaterales basales. Corazón sin trombos intracavitarios. Tronco de la arteria pulmonar menos dilatado, mide 32 mm. No se han agregado adenopatías mediastínicas. Linfonodos retropectorales bilaterales, sin cambios. Vía venosa central yugular derecha con extremo distal insinuado en aurícula derecha. Vía venosa izquierda con extremo distal en vena cava superior. Sonda enteral avanzada al abdomen. Resto del estudio sin cambios.

IMPRESIÓN:
Disminución de los focos de condensación apicales derechos. Resolución significativa del derrame pleural izquierdo, actualmente el leve. Leve aumento del derrame pleural derecho. Resto sin cambios.